Hallazgos:
Vía aérea principal permeable. Patrón en vidrio esmerilado, bilateral, simétrico y difuso, de predominio perihiliar asociado a engrosamiento de los septos interlobulillares dando el aspecto en “crazy paving”, con areas hipodensas correspondientes a enfisema. No se observa compromiso en zonas declives. Derrame pleural bilateral, mayor a derecha, aumentado respecto a TC previa. No se observa neumotorax. Adenopatías hiliares derechas y mediastinicas, la mayor de ellas es paratraqueal derecha, mide hasta 18 mm. de mayor tamaño que en estudio previo. Corazón de tamaño normal. Derrame pericardico laminar. Grandes vasos mediastínicos de trayecto y calibre normal. Discretas placas de ateroma calcificadas aorticas.

Impresión:
Alteración pulmonar con vidrio esmerilado y septos engrosados como hallazgos predominantes, en el contexto plantea como principales diagnósticos diferenciales infección pulmonar (considerando pneumocystis entre sus etiologias), edema mixto y hemorragia alveolar. Derrame pleural bilateral. Adenopatías mediastinicas.